Informe de TC de tórax

Hallazgos:
Examen técnicamente adecuado, con buena opacificación de la arteria pulmonar y sus ramas. No se observan defectos de llene en el árbol arterial pulmonar compatibles con trombos. Tronco de la arteria pulmonar de 24 mm de diámetro. Cámaras cardiacas de tamaño conservado, con relación VD/VI < 1. Grandes vasos mediastínicos de calibre conservado. Calcificaciones en la aorta torácica. No se observan linfonodos mediastínicos aumentados de tamaño. Superficies pleurales y pericardio sin alteraciones. Árbol traqueo-bronquial principal permeable. Pulmones adecuadamente insuflados, sin imágenes de condensación ni nódulos pulmonares sospechosos. Algunas calcificaciones puntiformes y lineales adyacentes a las ramas segmentarias para la língula y lóbulo inferior izquierda, inespecíficas. Mínimo enfisema centroacinar. Bula de 22 mm subpleural lingular. Esqueleto torácico sin lesiones. Hernia diafragmática con contenido adiposo posteromedial izquierda. Contenido denso en el lumen arterial de la subclavia izquierda, con pared que impresiona engrosada, hallazgo no caracterizable en este estudio.

Impresión:
Examen sin evidencias de tromboembolismo pulmonar. Mínimo enfisema. Hernia diafragmática izquierda no complicada. Contenido denso en el lumen arterial de la subclavia izquierda, con pared que impresiona engrosada, hallazgo no caracterizable en este estudio. Correlacionar con clínica y de estimarse clínicamente necesario completar con estudio dirigido.